Tomografía computada de tórax

Hallazgos:
Buena opacificación de la arteria pulmonar y sus ramas. No se observan defectos de llene en el árbol arterial pulmonar compatibles con trombos. Tronco de la arteria pulmonar de 32 mm de diámetro. Cámaras cardiacas aumentadas de tamaño de forma global. Pericardio fino. Leve ateromatosis parcialmente calcificada aortica y de las arterias coronarias. Catéter venoso central izquierdo, de inserción periférica con extremo distal en vena cava superior. Adenopatías subaorticas y subcarinales de hasta 12 mm. Derrame pleural laminar derecho. No observo neumotórax ni neumomediastino. Árbol traqueo-bronquial principal permeable. Tubo endotraqueal con extremo distal a 25 mm de la carina. En comparación con estudio previo han disminuido levemente las extensas opacidades pulmonares bilaterales, de similar distribución, corresponden a consolidación y vidrio esmerilado de predominio basal periférico, con leve retracción, sin distorsión de la arquitectura pulmonar. Sonda enteral con extremo distal en fondo gástrico.

Impresión:
Examen negativo para tromboembolismo pulmonar. Extensa neumonía multifocal con algunos elementos de organización, leve disminución de las opacidades. Adenopatías mediastínicas. Derrame pleural laminar derecho. Leve cardiomegalia. Dilatación del tronco de la arteria pulmonar, signo de hipertensión pulmonar. Ateromatosis aortocoronaria.